TC DE TÓRAX
HALLAZGOS: Árbol tráqueo-bronquial principal permeable. No se observan imágenes de condensación ni nódulos sospechosos. Superficies pleurales y pericardio sin alteraciones. Grandes vasos mediastínicos de trayecto y calibre normal. Placas ateromatosas mixtas, predominantemente hipodensas, en el arco aórtico y aorta descendente. Corazón de tamaño normal. No se observan linfonodos mediastínicos ni hiliares aumentados de tamaño. Esqueleto torácico sin lesiones agresivas evidentes.
IMPRESIÓN: Ateromatosis aórtica.